Informe de TC de tórax

Hallazgos:
Se logra adecuado contraste a nivel de arteria pulmonar y principales, lobares y segmentarias.No se identifican defectos de llene endoluminales compatibles con trombos. Arteria pulmonar de calibre normal, mide hasta 25mm de diámetro máximo. La relación ventrículo derecho - ventrículo izquierdo es menor a 1 y no se observa desviación del tabique interventricular hacia la izquierda. Aorta toráxica, troncos arteriales supra aórticos y arteria pulmonar de calibre normales y permeables. No se observa cardiomegalia ni derrame pericárdico. Árbol tráqueo-bronquial principal de calibre normal y permeable. Pulmones de volumen conservado. Atelectasias bibasales subsegmentarias. No se observa imágenes de condensación. Derrame pleural laminar a izquierda. No se observa linfonodos mediastínicos mayores a 10 mm. Adyacente al tercio distal del esófago, a nivel supradiafragmático, en situación posterior e izquierda, se observa imagen densa de 54 x 36 x 25mm., sin un claro plano graso entre ésta y el esófago.

Impresión:
Examen negativo para tromboembolismo pulmonar actual. Los hallazgos descritos en relación al esófago distal, podrían corresponder a un hematoma periesofágico. Atelectasias bibasales subsegmentarias. Mínimo derrame pleural izquierdo.